Descripción de hallazgos:
Examen técnicamente adecuado, con buena opacificación de la arteria pulmonar y sus ramas. No se observan defectos de llene en el árbol arterial pulmonar principal compatible con trombos. Tronco de la arteria pulmonar de 23 mm de diámetro. Cámaras cardiacas de tamaño conservado, con relación VD/VI < 1. Grandes vasos mediastínicos sin alteraciones. Adenopatia en cadena mamaria derecha de 11 mm Leve a moderado derrame pleural derecho. Condensación y atelectasia del lóbulo inferior derecho. Multiples nodulos pulmonares bilaterales de distintos tamaños de distribución al azar, algunos especulados, el de mayor tamaño de 9 mm en lóbulo medio. Árbol traqueo-bronquial principal permeable. Daño hepatico cronico

Impresión diagnóstica:
Examen sin evidencias de tromboembolismo pulmonar. Condensación y atelectasia del lóbulo inferior derecho. Leve a moderado derrame pleural derecho. Múltiples nódulos pulmonares bilaterales sugerentes de implante secundario. Adenopatía en cadena mamaria derecha. Daño hepatico cronico